Informe de TC de tórax
Hallazgos: Tráquea y bronquios principales permeables. Significativo aumento de tamaño de la lesión sólida del segmento anterior de lóbulo superior izquierdo, la cual mide 47 x 24 mm (previo 16 mm), se encuentra parcialmente marginada por tenue vidrio esmerilado y presenta centro levemente hipodenso. Los pequeños nódulos pulmonares izquierdos ya conocidos de 4 mm (imágenes 83, 119, 180), no han variado significativamente de tamaño aunque presentan discreta disminución de su densidad. No han aparecido nuevos nódulos pulmonares. Grandes vasos mediastínicos de calibre conservado, permeables. Superficies pleurales y pericardio sin alteraciones. Corazón de tamaño normal. Reservorio de quimioterapia en región pectoral izquierda, con catéter yugular izquierdo con extremo distal en vena braquiocefálica izquierda. No se observan linfonodos mediastínicos ni axilares mayores de 10 mm, aunque han aumentado de tamaño discretamente algunos linfonodos prevasculares contiguos a la lesión apical izquierda, observan uno de mayor tamaño que mide 8 mm (previamente 5 mm). El nódulo mamario derecho con compromiso del músculo pectoral mayor, impresiona de leve mayor tamaño, mide 30 mm (previo 26 mm). No se identifican lesiones de aspecto destructivo en el esqueleto torácico. Colecistolitiasis.
Impresión: Significativo aumento de tamaño de la lesión sólida del lóbulo superior izquierdo. Restantes nódulos pulmonares sin cambios de tamaño significativo. Discreto incremento del tamaño de la lesión mamaria derecha. Colecistolitiasis.